TOMOGRAFÍA COMPUTADA DE TÓRAX
DESCRIPCIÓN DE HALLAZGOS: Arbol traqueobronquial principal permeable. Grandes vasos mediastínicos de calibre y trayecto normal. Escasas placas de ateromatosis cálcica en arco aórtico. Pulmones adecuadamente insuflados sin imágenes de condensación. No se observan linfonodos mediastínicos aumentados de tamaño. No se observa derrame pleural ni neumotórax. Corazón de tamaño normal. No se observa derrame pericárdico. Moderada distensión del esófago con líquido y gas en su interior.
IMPRESIÓN: Sin signos de diseminación de su enfermedad de base. Moderada distensión esofágica.